Descripción de hallazgos: Leve artefacto de movimiento respiratorio. Adecuado contraste de arteria pulmonar y ramas principales. No se observan defectos de llene sugerentes de trombos. Tronco de la arteria pulmonar de calibre normal. Corazón de tamaño normal, con adecuada relación entre las cámaras. Aorta torácica de calibre normal. Linfonodos mediastínicos de tamaño normal. Vía aérea principal permeable. No se observan focos de condensación. Atelectasias subsegmentarias en el lóbulo inferior izquierdo. No se observa derrame pleural ni neumotórax.
Impresión: Examen sin evidencias de tromboembolia pulmonar.